Informe de TC de tórax
Descripción de hallazgos: Tráquea y bronquios principales permeables. Derrame pleural izquierdo leve, menor que en examen anterior. Se ha resuelto el derrame pleural derecho, no se observa neumotórax. Persiste engrosamiento septal liso pulmonar bilateral y del intersticio axial y el vidrio esmerilado. Han aparecido focos de condensación nodulares de márgenes mal definidos peribroncovasculares en los lóbulos superiores y lóbulo medio y focos de condensación periféricos en los segmentos anterior y posterior del lóbulo superior derecho. Disminución de tamaño de las atelectasias de los lóbulos inferiores. Corazón y vasos del mediastino sin cambios. No se observa derrame pericárdico. Linfonodos mediastínicos de hasta 11 mm. Resto del examen sin nuevos hallazgos relevantes que consignar.
Impresión diagnóstica: Resolución del derrame pleural derecho y disminución del derrame pleural izquierdo. Aparición de pequeños focos de condensación bilaterales, posiblemente de origen inflamatorio. Resto del examen sin variaciones significativas.